ANTECEDENTES:
Contusión costal derecho Obs fractura.

HALLAZGOS:
Tráquea y bronquios permeables, de calibre normal. Parénquima pulmonar sin focos de condensación ni nódulos sospechosos. No se observa derrame pleural o neumotórax. Grandes vasos del mediastino de trayecto y calibre normal. Corazón de tamaño normal. No se observan linfonodos mediastínicos o hiliares aumentados de tamaño. No se observan imágenes sospechosas de fracturas. No se observa aumento de volumen de partes blandas de la pared torácica o colecciones.

IMPRESIÓN DIAGNÓSTICA:
Examen sin hallazgos significativos.